Hallazgos:
Examen limitado por artefacto de movimientos respiratorio y adquisición en espiración. Adecuado contraste de arteria pulmonar y ramas principales. No se observa defectos de llene sugerentes de trombos. Tronco de la arteria pulmonar aumentado de calibre hasta 32 mm. Corazón de tamaño conservado. Aorta torácica permeable y de calibre normal, con algunas placas de ateromas finamente calcificadas. Linfonodos mediastínicos de tamaño normal. Tiroides aumentada de tamaño, con nódulos hipodensos bilaterales. Tráquea y bronquios fuentes permeables. Condensación y atelectasia parcial de los lóbulos inferiores y pequeño foco de condensación periférico lingular. Leve derrame pleural derecho. Nódulo sólido pleural apical izquierdo de aproximadamente 18 mm, con extensión a la pared torácica posterior, ya presente en tomografías previas. Alteración difusa de la densidad del esqueleto óseo, algunas zonas con componente de partes blandas y múltiples fracturas por aplastamiento de cuerpos vertebrales y del cuerpo del esternón (antecedente de mieloma). Nódulo sólido subcutáneo y dérmico de 10 mm en pared torácica derecha, de mayor tamaño.

Impresión:
Examen sin evidencias de tromboembolía pulmonar. Condensación y atelectasia parcial de língula y lóbulos inferiores. Leve derrame pleural derecho. Aumento de calibre del tronco de la arteria pulmonar. Nódulo sólido apical izquierdo sin cambios y nódulo subcutáneo torácico anterior derecho, de leve mayor tamaño.